INFORME DE TC DE TÓRAX
DESCRIPCIÓN DE HALLAZGOS: Adecuado contraste de arteria pulmonar y sus ramas principales. No se observa defecto de llene sugerente de trombos. Tronco de la arteria pulmonar de calibre normal, en este examen mide 27 mm. Corazón de tamaño conservado, con una relación VD/VI menor a 1. Aorta torácica permeable y de calibre normal. Árbol traqueo bronquial principal permeable. Cambios posquirúrgicos en lóbulo medio e inferior derecho, asociado a engrosamiento del intersticio periférico y atelectasia adyacente. El foco de condensación del lóbulo superior derecho ha aumentado de tamaño apareciendo una zona de menor densidad central sugerente de infarto. Ha aparecido además un foco de condensación lobulillar adyacente al foco de condensación. Moderado hidroneumotorax derecho, loculado. Atelectasia subsegmentarias bibasales. Superficies pleurales y pericárdicas sin alteraciones. Linfonodos mediastínicos de tamaño normal.
IMPRESIÓN: Examen sin evidencia de tromboembolismo pulmonar aguda o crónica. Aumento de tamaño del foco de condensación del lóbulo superior derecho. Cambios postquirurgicos en lóbulo medio e inferior. Hidroneumotorax derecho.